Descripción de hallazgos:
Tráquea y bronquios principales permeables. No se observa focos de condensación ni signos de una enfermedad pulmonar intersticial en el parénquima pulmonar. Pequeño nódulo de 2 mm. en el plano cisural del segmento posterior del lóbulo superior derecho. Banda atelectásica lineal en base pulmonar derecha. Corazón de tamaño normal. No se identifica derrame pericárdico. Calcificación de arterias coronarias y aorta. No se identifican linfonodos mediastínicos mayores de 10 mm. de diámetro. No se observa derrame pleural.

Impresión:
Pequeño nódulo pulmonar derecho. Ateromatosis aórtica y de arterias coronarias